Informe de TC de tórax

Hallazgos:
Vía aérea principal permeable. Pulmones bien insuflados. No se identifican focos de condensación ni elementos de enfermedad pulmonar difusa. En el segmento anteromedial del lóbulo inferior izquierdo se identifica nódulo calcificado de 2 mm, benigno. No se identifica neumotórax ni derrame pleural. Arteria pulmonar de calibre normal, mide 2.6 cm. Adenopatías paracardiacas y paracavas de hasta 8 mm. Silueta cardiaca de tamaño normal. Cálculo en el tercio medio del riñón derecho de 4 mm de diámetro mayor, no obstructivo.

Impresión:
TC sin evidencias de enfermedad pulmonar difusa. Adenopatías paracardiacas y paracavas. Nefrolitiasis derecha.